Hallazgos:
Se logra adecuado contraste a nivel de la arteria pulmonar y ramas segmentarias. No se observa defectos de llene sugerentes de trombos. La arteria pulmonar mide 29 mm. Las cámaras cardíacas impresionan de tamaño normal, con relación VD/VI menor a 1. Leve derrame pericárdico. Resto de los vasos mediastínicos impresionan de tamaño y trayecto normal. Derrame pleural moderado bilateral, sin signos de organización. Árbol tráqueo-bronquial principal permeable. Pulmones presentan engrosamiento liso de los septos interlobulillares de predominio bibasal leve engrosamiento del intersticio axial, asociado a aumento de la atenuación en vidrio esmerilado perihiliar bilateral de predominio derecho. En los segmentos superior del lóbulo inferior izquierdo y apicoposterior del lóbulo superior izquierdo se observa una masa espiculada, de 40 mm, que amputa los vasos y bronquiolos, tracciona la pleura parietal y la cisura mayor ipsilateral (imagen 123). Se identifica al menos otros 6 nódulos sólidos de hasta 18 mm ambos lóbulos izquierdos. No se identifica nódulos en el parénquima derecho. Adenopatías axilares bilaterales de hasta 20 mm. Linfonodos mediastínicos de hasta 11 mm. Atelectasias parciales de los lóbulos inferiores. Reservorio en región pectoral derecha, con extremo distal de catéter en vena cava superior. Aumento de densidad del tejido adiposo subcutáneo de la pared torácica anterior, con aspecto de edema.

Impresión:
Examen sin evidencias de tromboembolismo pulmonar. Derrame pleural moderado bilateral, de mayor cuantía. Signos de edema pulmonar. Resto sin variaciones con significativas.